TC de tórax
Hallazgos: Árbol traqueo-bronquial principal permeable. Trazas de enfisema centrolobulillar. Condensación periférica del segmento basal lateral del lóbulo inferior derecho ha aumentado levemente de tamaño, mide 14 x 24 mm y medía 13 x 21 mm; también han aumentado de tamaño un nódulo subpleural del segmento basal lateral del mismo lóbulo (imagen 224), de 7 a 11 mm y otro en el mismo segmento, de similares características, de 9 a 13 mm (imagen 236). Nódulo del segmento basal posterior del mismo lóbulo ha aumentado de 7 a 9 mm (236). Nódulo subpleural en segmento basal anteromedial del lóbulo inferior izquierdo (217), sin variaciones de tamaño respecto a TC previo. Nódulo subpleural del segmento basal lateral del lóbulo inferior izquierdo que ha aumentado de tamaño de 6 a 9 mm (235). Los restantes pequeños nódulos bilaterales periféricos, no han variado significativamente de tamaño. No han aparecido nuevos nódulos pulmonares. Superficies pleurales y pericardio sin alteraciones. Corazón de tamaño normal. Reservorio de quimioterapia derecho con extremo del catéter en vena cava superior. El resto de grandes vasos mediastínicos de calibre y trayecto conservado. No se observan adenopatías mediastínicas. Nódulo tiroideo derecho, sin cambios respecto a estudio previo. No se observan lesiones óseas infiltrativas evidentes. Esclerosis del cuerpo vertebral T4, sin variaciones. Pectus excavatum.
Impresión: Aumento de tamaño de algunas nódulos subpleurales de los lóbulos inferiores. Resto del estudio sin cambios significativos.